TC DE TÓRAX
HALLAZGOS: Limitado por artefacto de movimiento, buena opacificación de la arteria pulmonar y sus ramas. No se observan defectos de llene en el árbol arterial pulmonar compatibles con trombos en ramas principales y segmentarias proximales. Tronco de la arteria pulmonar de 26 mm de diámetro. Cámaras cardiacas de tamaño conservado, con relación VD/VI < 1. Pequeñas placas ateromatosas de aspecto vulnerable en el cayado aórtico y aorta descendente. Trombosis de la vena yugularr interna derecha, con múltiples colaterales en el cuello y pared torácica, conocida. No se observan linfonodos mediastínicos aumentados de tamaño. Superficies pleurales y pericardio sin alteraciones. Árbol traqueo-bronquial principal permeable. Atenuación difusa en vidrio esmerilado parcheado, bilateral, con áreas de atrapamiento aéreo. Leve enfisema pulmonar paraseptal bilateral. Algunos pequeños quistes pulmonares. Esqueleto torácico sin lesiones.
IMPRESIÓN: Ateromatosis aórtica con placas de aspecto vulnerable. Ulcerada del cayado aórtico. Enfermedad de la vía aérea pequeña con atenuación en vidrio esmerilado y áreas de atrapamiento aéreo. Leve enfisema pulmonar de predominio paraseptal